Informe de TC de tórax

Descripción de hallazgos:
Tráquea y bronquios permeables. Dilataciones bronquiales y bronquiolares en segmento de ambos lóbulos inferiores, con algunos tapones mucosos del. No se identifican áreas de condensación ni lesiones nodulares pulmonares. No hay evidencias de derrame pleural. Corazón aumento de tamaño a expensa de cavidades derechas de predominio auricular. Múltiples calcificaciones en arterias coronarias. Sondas de marcapaso bicameral, con extremo distal en septo ventricular derecho y en orejuela ipsilateral. Severa estenosis de la cava superior craneal al cayado de la vena ácigos, de resolución crítica de los cables de marcapaso sin lumen venoso permeable, similar situación similar hallazgos son evidentes en el tronco venoso izquierdo braquiocefálico. Estenosis filiforme del tronco venoso braquiocefálico derecho y vena yugular derecha, con caracteres de secuelas de trombosis. Importante circulación venosa colateral en mediastino. Buena representación de las venas subclavia y yugular interna izquierdas. Hipertrofia observación colateral de ambas venas mamarias internas y del sistema ácigos. No se identifican procesos expansivos. Arteria pulmonar de calibre normal. Aorta de calibre normal, con ateromatosis parcialmente calcificadas que compromete tronco vasculares supraaórticos. Placas de ateroma parcialmente calcificada en el cayado y aorta descendente. No se identifican hematomas murales. Múltiples linfonodos en mediastino superior no mayor de 6 mm. Tronco vasculares supraaórticos permeables. Linfonodo prominente 8 mm paratraqueal superior derecho y pequeña adenopatía axilar izquierda de 12 mm. No se identifican otra adenopatías categóricas. No se identifican lesiones óseas destructivas. Importantes cambios degenerativo de la columna cervicodorsal y desviación dextroconvexa dorsolumbar. Fracturas consolidadas en arcos costales derechos.

Impresión:
Ausencia de representación del lumen de la vena cava superior craneal a la vena ácigos, así como el tronco venoso izquierdo, y estenosis filiforme del tronco venoso y la vena yugular interna derechas, probablemente secuelas de trombosis no recanalizada, circulación venosa colateral extensa en mediastino. Ateromatosis de la aorta torácica , coronaria y tronco vasculares supraaórticos Dilatación de cavidades cardíacas derechas, de predominio auricular. Bronquiectasias y bronquiolectasias ambos lóbulos inferiores. Pequeña adenopatía axilar izquierda, de carácter inespecífico.